TC de tórax
Hallazgos: Tráquea y bronquios principales permeables. Pulmones adecuadamente insuflados. Pequeños nódulos pulmonares bilaterales, sin cambios respecto a estudio previo. No han aparecido otros nódulos. No se observan imágenes de condensación. Superficies pleurales sin alteraciones. Corazón de tamaño normal. No se identifica derrame pericárdico. Calcificaciones coronarias. Grandes vasos mediastínicos de trayecto y calibre normales. Placas de ateroma calcificadas en el arco aórtico y en vasos supraaórticos. No se identifican adenopatías mediastínicas. Reservorio de QMT en pared torácica superior derecha, extremo de catéter en aurícula derecha. Cambios degenerativos extensos en columna dorsal, sin evidencia de lesiones de aspecto agresivo.
Impresión: Pequeños nódulos pulmonares estables en número y tamaño. Ateromatosis aortocoronaria.